TC de tórax

Hallazgos:
Tubo traqueal con extremo en bronquio derecho. Bronquios principales permeables, ocupación parcial por secreciones del bronquio derecho. Extensa alteración del parénquima pulmonar caracterizada por relleno alveolar multifocal, sin áreas de cavitación, con broncograma aéreo, que no era evidente en estudio previo. Leve derrame pleural bilateral mayor a derecha, no evidente en estudio previo. Poliadenopatías cervicales bajas, mediastínicas subcarinales, prevasculares y paratraqueales, de mayor tamaño que en estudio previo. No observo derrame pericárdico. Extenso edema de las partes blandas de la pared torácica. Vía venosa por subclavia izquierda con extremo en vena cava superior. Corazón y vasos mediastino de calibre normal, tras la administración de contraste no se hizo evidente tromboembolismo central ni alteraciones aórticas. Imágenes de abdomen superior se aprecia adenopatías retroperitoneales, sin cambios significativos respecto a estudio previo

Impresión:
Extensa alteración pulmonar multifocal con relleno alveolar como hallazgo predominante, que plantea como principal diagnóstico una hemorragia alveolar, parece menos probable distress. Adenopatías cervicales, mediastínicas y retroperitoneales, algunas han permanecido estables y otras han aumentado de tamaño.